TC de tórax
Descripción de hallazgos: Árbol tráqueo-bronquial principal permeable. Estructuras aéreas de pequeño tamaño paratraqueales derechas. Engrosamiento de las paredes bronquiales centrales y periféricas con imágenes de impactación mucosa, mayor en los lóbulos inferiores. Opacidad retráctil apical derecha asociada a bronquiectasias, de aspecto residual y leves cambios cicatriciales apicales izquierdos. Opacidad focal de relleno alveolar en lóbulo superior izquierdo. Escaso enfisema centrolobulilar de predominio en lóbulos superiores. Múltiples nódulos centrolobulillares con aspecto de árbol en brote de predominio en ambos lóbulos inferiores, asociado a focos condensación en los lóbulos inferiores y un pequeño foco en el lóbulo medio. Aorta ascendente en su porción tubular mide 48 mm, en la raíz 36 mm y la aorta descendente 32 mm. Dilatación focal en el cayado aórtico con diámetro de 32 mm a este nivel. Corazón de tamaño normal Tronco de la pulmonar de calibre normal. No se observa derrame pleural ni neumotórax. No se observa linfonodos mediastínicos aumentados de tamaño. Esqueleto óseo sin lesiones destructivas.
Impresión: Focos de condensación multifocal bilateral asociado a signos de bronquiolitis infecciosa. Existe la posibilidad que corresponda a una reactivación tuberculosa, sin embargo su ubicación no es característica de la enfermedad. Bronquiectasias bilaterales. Impactación mucosa de la vía aérea distal. Secuelas de TBC en los lóbulos superiores. Escaso enfisema centrolobulillar. Dilatación aneurismática de la aorta ascendente.